Informe de TC de tórax
Hallazgos: Presencia de abundante artefacto de movimiento respiratorio y escasa insuflación lograda. Aumento del derrame pleural a derecha, el que presenta imágenes densas hacia su aspecto basal y posterior de aspecto hemático. El derrame pleural a izquierda es de leve menor cuantía, presentando escasa burbujas en su espesor. En ambos hemitórax se observan adherencias pleurales. Persisten las condensaciones parciales de ambos lóbulos superiores, mayor a derecha, donde se ha agregado mayor componente atelectásico, dado aumento del derrame ipsilateral. Leve enfisema pulmonar de predominio en ambos lóbulos superiores. Nódulo pulmonar de 5 mm en el lóbulo superior izquierdo, sin variaciones. Persiste imagen densa en el espacio extrapleural a nivel del vértice pulmonar izquierdo, ligeramente más hipodenso respecto al examen previo. Corazón de tamaño normal. No se observa derrame pericárdico. Dilatación del tronco de la arteria pulmonar que mide 34 mm, resto de los grandes vasos mediastínicos de trayecto y calibre conservado. Ateromatosis aórtica y de troncos supra aórticos. Adenopatías mediastínicas, sin variaciones. Vía venosa yugular izquierda y supraclavia derecha, sin variaciones.
Impresión diagnóstica: Aumento del derrame pleural a derecha, con componente hemático compatible con sangrado reciente. Disminución del derrame pleural izquierdo, el cual contiene algunas burbujas en su espesor. Persiste consolidación de LSD, y mayor atelectasia del campo pulmonar derecho el contexto del aumento del derrame y ya descrito.